Informe de TC de tórax

Descripción de hallazgos:
Adecuada opacificación de la arteria pulmonar y sus ramas. En el presente control hay resolución del trombo de la rama para el segmento lingular. No se reconocen otros defectos de llene en el árbol arterial pulmonar. Tronco de la arteria pulmonar de 21 mm de diámetro. Corazón de tamaño conservado, con relación VD/VI menor a 1. Superficie pericárdica sin alteraciones. Mínimas placas de ateroma calcificadas en el arco y aorta descendente. No se observan adenopatías mediastínicas ni nódulos pulmonares mayores de 5 mm. No se aprecia derrame pleural. Resolución practicamente total de las imágenes de consolidación y opacidades en vidrio esmerilado bilaterales descritos en el examen previo. Solamente persiste un pequeño foco de vidrio esmerilado basal posterior de 8 mm. No han aparecido nódulos sospechosos. Esqueleto torácico sin lesiones óseas traumáticas ni destructivas. Cambios degenerativos en la columna dorsal.

Impresión:
Estudio actual sin evidencia de tromboembolismo pulmonar. Resolución del trombo del segmento lingular. Resolución prácticamente total de las opacidades pulmonares bilaterales. Resto del estudio sin cambios.